TOMOGRAFÍA COMPUTADA DE TÓRAX
HALLAZGOS: Tráquea y bronquios permeables, de calibre normal. Derrame pleural bilateral leve asociado a atelectasias en ambos lóbulos inferiores, similar al estudio anterior. No se han agregado focos de condensación. Corazón y grandes vasos sin variaciones. Trombosis de vena cava superior y tronco braquiocefálico izquierdo descrito previamente. Linfonodos mediastínicos aumentados de tamaño sin cambios.